TOMOGRAFÍA COMPUTADA DE TÓRAX
HALLAZGOS: Tráquea y bronquios principales permeables. Traqueoceles posterolaterales derechos, no complicados. Estabilidad del compromiso pulmonar difuso caracterizado por retículo subpleural bilateral, de predominio periférico, asociado a tenue vidrio esmerilado y bronquiolectasias y bronquiectasias por tracción. Este compromiso parenquimatoso impresiona mayor al 20% del volumen pulmonar. Engrosamientos subpleurales en lóbulos superiores y lóbulo medio asociados a las bronquiolectasias y quistes subpleurales en bases pulmonares, sin progresión significativa con respecto a estudio previo. Quistes pulmonares del LSI de mayor tamaño, actualmente el mayor mide 75 mm (previamente 60 mm). Se agregado un quiste subpleural en el segmento apical del lóbulo superior derecho. No han aparecido focos de condensación ni nódulos sospechosos. No se aprecia derrame pleural. Corazón de tamaño normal. Pericardio fino. Aorta torácica de calibre normal, con mínimas calcificaciones parietales. Pequeña calcificación en arteria subclavia izquierda. Tronco de la arteria pulmonar de 32 mm, sin cambios. Esófago distal con contenido líquido aéreo. Adenopatía paratraqueal derecha de 11 mm e hiliares bilaterales de hasta 12 mm sin cambios. Esqueleto torácico sin lesiones destructivas.
IMPRESIÓN DIAGNÓSTICA: Enfermedad pulmonar intersticial difusa con patrón de NSIP fibrosa, estable respecto al estudio previo. La estimación del compromiso parenquimatoso impresiona mayor al 20% de volumen pulmonar. Aumento de tamaño de la lesión quística del lóbulo superior izquierdo. Resto sin cambios.